Informe de TC de tórax

Descripción de hallazgos:
Vía aérea principal permeable. Múltiples focos de vidrio esmerilado pequeños parcheados de morfología nodular, peribroncovasculares y periféricos en todos los lóbulos, con predominio superior. No se observa focos de condensación ni derrame pleural. Grandes vasos mediastínicos de calibre normal. Corazón de tamaño normal, no se observa derrame pericárdico. No se identificaron adenopatías. Sin lesiones óseas de carácter agresivo.

Impresión:
Neumonía multifocal con patrón altamente sugerente de Covid 19.